Hallazgos: Árbol tráqueo-bronquial principal permeable, escasa secreción traqueal de aspecto mucoso. Grandes vasos mediastínicos de trayecto y calibre normal. Enfisema pulmonar centrolobulilllar y paraseptal moderado a severo. Se observan nódulos en los siguientes segmentos: Lingular superior: 31 mm de diámetro mayor, lobulado, de aspecto neoplásico. Lingular superior: dos opacidades nodulares, la mayor de 8 mm, periféricas a la lesión previamente descrita. Superior del lóbulo inferior izquierdo: 16 mm de diámetro. Adenopatías mediastínicas aumentadas de tamaño, de hasta 25 mm que afectan principalmente los grupos ganglionares paratraqueal inferior bilateral, ventana aortopulmonar, subcarinal, traqueobronquiales e hiliares izquierdas. Corazón de tamaño normal. Aorta torácica y ramas principales aorticas con calcificaciones parietales y engrosamiento irregulares no obstructivos de placas de ateroma. Lesiones focales hepáticas de carácter sólido de hasta 39 mm. Lesiones focales renales de aspecto quístico simple.
Impresión: Nódulos pulmonares izquierdos de aspecto neoplásico. Adenopatías mediastínicas. Enfisema pulmonar moderado a severo. Extensa ateromatosis aórtica y de sus ramas principales. Lesiones focales hepáticas de aspecto metastásico.